Descripción de hallazgos:
Examen técnicamente adecuado, con buena opacificación de la arteria pulmonar y sus ramas. No se observan defectos de llene en el árbol arterial pulmonar compatibles con trombos. Grandes vasos mediastínicos sin alteraciones. Tronco de la arteria pulmonar de 28 mm de diámetro. Algunas placas aorticas calcificadas Cámaras cardiacas de tamaño conservado, con relación VD/VI menor a 1. No se observan linfonodos mediastínicos mayores de 10 mm de diámetro menor. Superficies pleurales y pericardio sin alteraciones. Árbol traqueo-bronquial principal permeable. Pulmones adecuadamente insuflados, sin imágenes de condensación ni nódulos sospechosos. Esqueleto torácico sin lesiones traumáticas ni destructivas evidentes. Incidentalmente se observa una colección líquida de 58 x 45 x 65 mm de diámetro en el tejido celular subcutáneo profundo del hemiabdomen superior.

Impresión diagnóstica:
Examen sin evidencias de tromboembolismo pulmonar. Ateromatosis aórtica calcificada. Colección liquida del tejido celular subcutáneo del hemiabdomen superior.